TC DE TÓRAX

DESCRIPCIÓN DE HALLAZGOS:
Clips quirúrgicos en mediastino anterior, con imagen densa parietal en aorta ascendente proximal, compatible con material protésico y cambios post quirúrgicos. Medidas de la aorta: Segmento Medida (mm) Anillo valvular aórtico 30 Porción sinusal 43 Unión sino-tubular 28 Aorta ascendente proximal 32 Aorta ascendente distal 31 Arco aórtico transverso 28 Arco aórtico distal 25 Istmo 24 Aorta descendente 22 Aorta infradiafragmática 23 Aorta a la altura del tronco celíaco 23 Aorta a la altura de la arteria mesentérica superior 21 Aorta a la altura de las arterias renales 18 Aorta infrarrenal 18 Tronco de la arteria pulmonar de 28 mm de diámetro. Corazón de tamaño normal, con aumento de grosor de las paredes del ventrículo izquierdo. Linfonodos mediastínicos de tamaño normal. Superficies pleurales y pericardio sin alteraciones. Árbol traqueo-bronquial principal permeable. Campos pulmonares sin imágenes de condensación ni nódulos mayores de 5mm. Esqueleto torácico sin lesiones. Alambres de cerclaje esternal continuos, con presencia de tejido adiposo entre el esternón y el corazón.

IMPRESIÓN:
Cambios post quirúrgicos de válvula y de raíz aortica. Dilatación de raíz aortica en región sinusal. Hipertrofia ventricular izquierda.